Tomografía computada de tórax

Descripción de hallazgos:
Vía aérea central permeable de calibre normal, no observo bronquiectasias. Parénquima pulmonar de volumen y arquitectura conservados, sin signos de enfermedad pulmonar intersticial. Placas pleurales calcificadas bilaterales, más abundantes en el hemitórax izquierdo. Corazón y vasos del mediastino de calibre y trayecto normal, calcificación severa de arterias coronarias, calcificación moderada de la aorta torácica. No observo derrame pleural ni pericárdico. No hay adenopatías mediastínicas, signos de lipomatosis del mediastino prevascular. En imagen de abdomen superior se observa varios quistes renales. Cambios degenerativos disco vertebrales en segmento dorsal bajo.

Impresión:
Placas pleurales calcificadas, consistente con enfermedad pleural por exposición al asbesto. Ateromatosis aortocoronaria.